INFORME DE TC DE TÓRAX

HALLAZGOS:
Tubo de traqueostomía a 33 mm de la carina. Árbol traqueo bronquial principal permeable. Ya no se observa la ocupación por secreciones de los bronquios lobares inferiores bilaterales. Atelectasia - condensación de ambos lóbulos inferiores, de leve menor cuantía a izquierda. No se observa derrame pleural ni nódulos pulmonares sospechosos. Corazón de tamaño normal. Persiste la mínima cantidad de líquido pericárdico. Grandes vasos mediastínicos de calibre conservado. Catéter venoso central yugular derecho, con extremo distal en la confluencia de los troncos braquiocefálicos. No se identifican linfonodos mediastìnicos aumentados de tamaño. Esqueleto óseo sin lesiones destructivas. Persisten sin cambios las extensas calcificaciones en relación a clavículas y primeras articulaciones costo - esternales.

IMPRESIÓN:
Atelectasias parciales de lóbulos inferiores.